HALLAZGOS: Árbol tráqueo-bronquial principal permeable. Grandes vasos mediastínicos de trayecto y calibre normal. Calcificaciones parietales de la aorta. Pulmones bien insuflados, sin imágenes de condensación. Opacidad en vidrio esmerilado en el segmento posterior del LSD, con algunas bronquioloectasias por tracción y en el segmento anterior del LSI, sugerentes de fibrosis. Signos de enfisema centrolobulillar lingular inferior. Leve engrosamiento peribronquial. Nódulo en relación a la cisura derecha de 6 mm, sin cambios. Nódulo sólido de 3 mm en el segmento basal lateral del lóbulo inferior derecho, sin cambios. No se observa derrame pleural. No se observan linfonodos mediastínicos aumentados de tamaño. Corazón de tamaño normal.
IMPRESIÓN DIAGNÓSTICA: Control de nódulos pulmonares sin cambios. Ateromatosis aórtica.